Hallazgos: Vía aérea principal permeable. No se observa condensaciones. Persisten sin cambios desde 2017 tenues nódulos en vidrio esmerilado en los lóbulos superiores de hasta 10 mm. No han aparecido otros nódulos. No se observa derrame pleural ni adenopatías. Pequeños nódulos hipodensos tiroideos izquierdos. Grandes vasos mediastínicos permeables y de calibre normal. Corazón de tamaño normal, no se observa derrame pericárdico. Persisten algunas lesiones insuflativas en algunas vértebras dorsales y lumbares de densidad mixta, sin variaciones, especialmente T5. No se observa fracturas. Leve mayor tamaño de la lesión de partes blandas exofítica de la pared torácica anterior paraesternal izquierdo, mide 17 mm y medía 15 mm.
Impresión: Leve mayor tamaño de la lesión de partes blandas torácica anterior izquierda. El resto del estudio no muestra cambios significativos.